TC DE TÓRAX

DESCRIPCIÓN DE HALLAZGOS:
Árbol traqueobronquial principal permeable. Dilatación bronquial cilíndrica bilateral difusa. No se identifican focos de condensación ni nódulos sospechosos. Pequeño foco de fibrosis en el segmento basal posterior del lóbulo inferior derecho, adyacente a prominente osteofito de la columna dorsal. Superficie pleural sin alteraciones. Corazón de tamaño normal. Pericardio fino. Grandes vasos mediastínicos de calibre y trayecto normal. No se observan adenopatías. Esqueleto sin lesiones de aspecto agresivo. Pequeña hernia hiatal por deslizamiento. Disminución difusa de la densidad hepática. Cálculo calcificado en el lumen vesicular.

IMPRESIÓN:
Bronquiectasias bilaterales. Esteatosis hepática difusa. Colelitiasis.